Tomografía computada de tórax
Descripción de hallazgos: Árbol traqueo bronquial principal permeable. Pulmones sin focos de condensación. Pequeño nódulo poligonal de 5 mm, en relación a cisura menor (imagen 180), que por sus características impresiona corresponder a un linfonodo. No se observan nódulos de aspecto sospechoso. No se observa derrame pleural. Superficies pleurales y pericardio sin lesiones. Corazón de tamaño normal. Grandes vasos mediastínicos de calibre normal. Como variante anatómica la arteria carótida común izquierda nace del tronco braquiocefálico. Placas hipodensas con calcificaciones en arco aórtico, aorta descendente, vasos supraorticos. Calcificación en porción sinusal de aorta ascendente. Tenue calcificaciones en el territorio coronario izquierdo. Linfonodos de tamaño normal. No se observan lesiones infiltrativas en esqueleto torácico. Nódulos tiroideos, de mayor cuantía en lóbulo izquierdo.
Impresión: Ateromatosis aórtica y coronaria. Nódulos tiroideos.